TC DE TÓRAX
HALLAZGOS: Se logra adecuado contraste a nivel de arteria pulmonar y ramas segmentarias. No se observan defectos de llene luminales sugerentes de trombo. Arteria pulmonar de calibre normal a nivel de la bifurcación. Cámaras cardiacas de tamaño normal, sin desviación de septo y con relación VD/VI menor a 1. Grandes vasos mediastínicos de trayecto y calibre normal. Catéter-reservorio pectoral izquierdo, con su extremo distal en vena cava superior. Vía venosa central yugular derecha con extremo distal en vena cava superior. Árbol tráqueo-bronquial principal permeable. Bronquiectasias cilíndricas bilaterales, mayor en los lóbulos inferiores, con fenómenos de impactación mucosa de la vía aérea distal. Pulmones bien insuflados, sin imágenes de condensación. No se observa derrame pleural ni neumotórax. No se observa linfonodos mediastínicos aumentados de tamaño.
IMPRESIÓN: Examen sin evidencias de tromboembolismo pulmonar. Bronquiectasias cilíndricas bilaterales.